Tomografía computada de tórax

Descripción de hallazgos:
Se obtiene contraste adecuado de la arteria pulmonar. Tronco de la arteria pulmonar de calibre normal. No se observa imágenes de trombo. Câmaras cardíacas de tamaño normal. Relacion VD/VI menor a 1. No se observa dilatacion de artérias bronquiales. Árbol tráqueo-bronquial principal permeable. Aorta de calibre normal. Placa ateromatosa calcificada en la aorta descendente proximal y en arterias coronarias. Pulmones bien insuflados, sin sombras de condensación ni nódulos. No se observa derrame pleural. No se observa linfonodos mediastínicos aumentados de tamaño.

Impresión:
Examen sin evidencias de tromboembolia pulmonar.